Descripción de hallazgos:
Tráquea y bronquios permeables y de calibre normal. Focos de aumento de densidad en vidrio esmerilado en el lóbulo superior derecho, foco de condensación peribronquial en LID que han disminuido muy levemente respecto de examen anterior. LA condensación del LII no presenta variaciones significativas. Derrame pleural izquierdo, con signos de tabicación, de mayor cuantía que en estudio previo. Derrame pleural derecho leve, con discreto aumento. No se observan nódulos pulmonares. Grandes vasos mediastínicos de trayecto y calibre conservados. Aorta ascendente mide 31 mm y su porción descendente alcanza 23mm. El tronco de la arteria pulmonar mide 26 mm. Calcificaciones parietales en Aorta y arterias coronarias. Corazón aumentado de tamaño. No se evidencian engrosamiento ni derrame pericárdico. Linfonodos mediastínicos e hiliares levemente aumentados de tamaño, midiendo hasta 10mm a nivel paratraqueal bajo.

Impresión diagnóstica:
Derrame pleural izquierdo tabicado que ha aumentado al comparar con examen previo. Focos de condensación sin variaciones importantes respecto de examen previo. Derrame derecho leve. Arteriosclerosis aórtica y de arterias coronarias.